INFORME DE TC DE TÓRAX

HALLAZGOS:
Reservorio de quimioterapia en la región pectoral derecha con extremo distal en vena cava superior. Tráquea y bronquios principales permeables y de calibre normal. Escasa cantidad de secreciones en la tráquea. En segmento posterior del lóbulo superior derecho se observa nódulo en vidrio esmerilado, que mide 5 mm, sin cambios (Imagen 157). Sin derrame pleural ni neumotórax. No se observa linfonodos mediastínicos mayores de 10 mm. Corazón de tamaño normal. Leve derrame pericárdico. Grandes vasos mediastínicos de trayecto y calibre normal. Cambios degenerativos de columna lumbar.

IMPRESIÓN:
Nódulo en vidrio esmerilado en lóbulo superior derecho, sin cambios.